TC DE TÓRAX
HALLAZGOS: Vía aérea principal permeable. No se observan imágenes de condensación. Persiste nódulo de 4 mm en segmento medial del lóbulo medio (imagen 155) y pequeña opacidad nodular de la língula (imagen 227), sin cambios. No han aparecido nuevos nódulos pulmonares sospechosos Pequeños nódulos calcificados, benignos, sin cambios. Densidades lineales subpleurales en el segmento anterior de lóbulo superior derecho, inespecíficas, sin cambios. Pericardio normal. No se observa derrame pleural. Aorta y troncos supraaórticos con placas de ateroma parcialmente calcificadas, persistiendo la placa polipoidea en el arco distal, sin cambios. La arteria vertebral izquierda nace del arco aórtico, como variante anatómica. No se observa adenopatías mediastínicas. Esqueleto torácico sin signos lesiones traumáticas ni destructivas evidentes. Reservorio de quimioterapia en región pectoral izquierda, con catéter con extremo distal en aurícula derecha. Pequeña hernia hiatal por deslizamiento.
IMPRESIÓN: Nódulo pulmonar derecho de naturaleza indeterminada, estable en tamaño. Ateromatosis aórtica, con placa polipoidea en el arco distal, sin cambios. Pequeña hernia hiatal.